TOMOGRAFÍA COMPUTADA DE TÓRAX

DESCRIPCIÓN DE HALLAZGOS:
Traquea y bronquios permeables. Bronquiectasias en el lóbulo inferior izquierdo, sin cambios. No se observan focos de condensación o nódulos sospechosos. Opacidades nodulares visibles previamente sin variaciones. No se observa derrame pleural. Grandes vasos mediastínicos y corazón sin cambios. No se observan adenopatías hiliares o mediastínicas.

IMPRESIÓN:
Examen sin hallazgos sugerentes de compromiso secundario en el tórax. Bronquiectasias.